TC de tórax
Hallazgos: Arbol traqueo-bronquial principal permeable. Parénquima pulmonar sin imágenes de condensación o signos de enfermedad intersticial. Pequeño nódulo calcificado de 2 mm en el segmento superior del lóbulo inferior izquierdo, benigno. No se observan linfonodos mediastínicos aumentados de tamaño. Corazón de tamaño normal. Pericardio sin alteraciones. Grandes vasos mediastínicos de trayecto y calibre normales. No se observa derrame pleural. Esqueleto torácico sin alteraciones.
Impresión diagnóstica: Examen sin hallazgos significativos.